TC DE TÓRAX
HALLAZGOS: En el mediastino anterior, en el espacio prevascular y por delante de la raíz aórtica, se identifica una masa de partes blandas homogénea, de contornos lobulados y bien definidos, que se extiende hacia el hemitórax derecho desplazando los grandes vasos y el parénquima pulmonar, sin infiltrarlos. No presenta áreas quísticas, hipodensas ni calcificaciones en su espesor. Mide 8 x 7 x 8 cm en sus diámetros transverso, anteroposterior y cefalocaudal respectivamente. Árbol traqueo-bronquial principal permeable. Pulmones sin imágenes de condensación ni nódulos. Atelectasias subsegmentarias en LSD, lóbulo medio y LII. Algunas áreas en mosaico y otras con leve retículo periosteofíticas en el segmento basal medial del LID. Leve engrosamiento pleural basal izquierdo y posible derrame marginal. Leve derrame pericárdico. Corazón de tamaño normal. Grandes vasos mediastínicos de trayecto y calibre normales. Placas calcificadas en el arco aórtico y arterias coronarias. No se observa linfonodos mediastínicos aumentados de tamaño. Esqueleto torácico sin lesiones destructivas ni infiltrativas evidentes. Tiroides aumentada de tamaño, con múltiples nódulos en ambos lóbulos. Colecistolitiasis y adenopatías en el ligamento gastrohepático de hasta 11mm.
IMPRESIÓN DIAGNÓSTICA: Masa del mediastino anterior compatible con un timoma. Leve engrosamiento pleural basal izquierdo. Leve derrame pericárdico. Ateromatosis aortocoronaria. Bocio multinodular.